Tomografía computada de tórax
Hallazgos: Árbol traqueo-bronquial principal permeable. Nódulo subpleural de 3 mm en el segmento posterior del LSD (imagen 114) de menor tamaño (previo 6 mm), con resolución del vidrio esmerilado adyacente. Nódulo sólido de 7 mm en el segmento superior del LID (imagen 149, previo 8 mm). Nódulos sólidos de 6 y 8 mm en el segmento basal lateral del LII (imágenes 191 y 195) y dos nódulos de 5 mm en el segmento basal posterior del LII (imágenes 183 y 188), de leve menor tamaño. Otros pequeños nódulos bilaterales que han permanecido estables o han disminuido levemente de tamaño. No se observa imágenes de condensación. Cambios postquirúrgicos pleuropulmonares del lóbulo inferior izquierdo. No se identifica derrame pleural ni pericárdico. Corazón de tamaño normal. Grandes vasos mediastínicos de trayecto y calibre normales. Linfonodos mediastínicos e hiliares bilaterales menores de 10 mm y de menor tamaño que en examen previo. Esqueleto torácico sin lesiones traumáticas ni infiltrativas. Mastectomía izquierda.
Impresión: Leve disminución de tamaño de los nódulos pulmonares bilaterales y regresión de las adenopatías hiliares y mediastínicas.